Tomografía computada de tórax

Hallazgos:
Tráquea y bronquios de calibre normal, permeables. No se han agregado lesiones nodulares pulmonares ni áreas de condensación. Corazón de tamaño normal. Calcificaciones en arterias coronarias. Arteria pulmonar de calibre normal. Aorta de calibre normal, levemente elongada, con placas de ateroma calcificadas en las paredes. Vena cava superior y tronco vasculares supraaórticos de calibre normales. No se han agregado adenopatías mediastínicas ni axilares. Pared torácica sin lesiones. No se identifican lesiones óseas destructivas. Cambios degenerativos de la columna dorsal.

Impresión diagnóstica:
Control Ca de colon. Examen sin evidencias de compromiso metastásico intratorácico por su enfermedad de base.